TC de tórax
Descripción de hallazgos: Los linfonodos para aórtico y prevascular no han variado de tamaño. No han aparecido nódulos pulmonares. El patrón intersticial con elementos de fibrosis de distribución preferentemente cortical no presenta variaciones. Placa pleural calcificada en la base derecha y otros en el tercio superior de este hemitórax. Árbol traqueo bronquial principal permeable. Lobectomía inferior izquierda. No se observa signos de recidiva local, a nivel del muñón bronquial. La cantidad de líquido en la base de la cavidad pleural izquierda ha disminuido en relación a control previo.
Impresión diagnóstica: Control de Ca pulmonar, sin evidencias de recidiva local. Enfermedad pulmonar intersticial con elementos de fibrosis, posiblemente asbestosis por la asociación con placas pleurales calcificadas.